TC de tórax

Descripción de hallazgos:
Árbol traqueo-bronquial principal permeable. Bronquiectasias cilíndricas en lóbulos inferiores y segmento lingular. No se observa focos de condensación. Pequeñas impactaciones mucosas de la vía aérea periférica. Algunas áreas de reticulado subpleural y vidrio esmerilado en segmentos posteriores de lóbulos inferiores y língula, con algunas bandas subpleurales y leve disminución de volumen de los segmentos comprometidos, que muestran leve progresión respecto a examen previo. No se observa panal. Pequeñas áreas de enfisema centrolobulillar y paraseptal en ambos campos pulmonares. No se observa nódulos mayores de 4 mm. No se observa derrame pleural ni pericárdico. Corazón de tamaño normal. Calcificaciones coronarias. Placas de ateroma parcialmente calcificadas parietales aórticas, de superficie irregular. Grandes vasos mediastínicos de calibre y trayecto normales. Algunos linfonodos hiliares derechos calcificados. Linfonodo del ligamento pulmonar izquierdo aumentado de tamaño de 9 mm, sin cambios. Espondilosis dorsal. No se observa lesiones óseas trumáticas ni infiltativas. Foco de enostosis del séptimo arco costal posterior izquierdo. Imagen hipodensa de 8 mm en lóbulo tiroideo izquierdo. Pequeña hernia hiatal por deslizamiento.

Impresión:
Enfermedad pulmonar intersticial leve, con algunos elementos de fibrosis, de leve mayor cuantía que en examen previo. Enfisema pulmonar leve. Bronquiectasias bilaterales. Pequeña adenopatía del ligamento pulmonar izquierdo, sin cambios. Ateromatosis aorto-coronaria. Nódulo tiroideo izquierdo. Pequeña hernia hiatal.